Tomografía computada de tórax
Descripción de hallazgos: Tráquea y bronquios de calibre normal, permeables. Nódulos pulmonares de 3 mm en lóbulo superior derecho (imagen 92) y en lóbulo superior izquierdo (imagen 76). Banda atelectásica subsegmentaria ambos lóbulo inferiores. No se identifican áreas de condensación. No hay evidencias de derrame pleural. Corazón de tamaño normal. Importantes calcificaciones valvulares aórticas. Leve derrame pericárdico. Dilatación de la raíz aórtica de 42 mm y nivel la aorta ascendente tubular de 48mm. Cayado aórtico de calibre normal, con placa de ateroma calcificada en las paredes, al igual que en la aorta descendente, la que se encuentra elongada. Calcificación en origen de troncos vasculares supraaórticos. Origen común de de la carótida común izquierda desde el tronco braquiocefálico. Pequeña adenopatía paracardiaca derecha de 4mm con alteración en la impregnación. No se identifican otras adenopatías en mediastino. No se observan lesiones óseas destructivas. Cambios degenerativos de la columna dorsal.
Impresión: Control Ca de recto en etapificación. Pequeños nódulos pulmonares, indeterminados. Adenopatía paracardiaca derecha. Válvulo esclerosis aórtica avanzada. Dilatación de la raíz y aorta torácica ascendente. Ateromatosis cálcica aórtica y de troncos vasculares supraaórticos. Leve derrame pericárdico.